Tomografía computada de tórax

Hallazgos:
Árbol traqueo-bronquial principal permeable. Leve engrosamiento bilateral de las paredes bronquiales. Extenso enfisema centrolobulillar en ambos campos pulmonares Atelectasia y condensación parcial de lóbulos inferiores y língula, mayor en LID. Nódulo de 4 mm en segmento anterior del lòbulo superior derecho. Nódulo paracisural derecho, con aspecto de linfonodo intrapulmonar. Derrame pleural laminar bilateral. Corazón de tamaño conservado. Presencia de placas ateromatosas calcificadas en relación al cayado de la aorta y arterias coronarias. Grandes vasos mediastínicos de trayecto y calibre conservado. El tronco de la arteria pulmonar mide 27 mm. No se observan linfonodos mediastínicos aumentados de tamaño. No se observan lesiones óseas traumáticas ni destructivas en estas proyecciones. Catéter venoso yugular derecho con su extremo distal a nivel de la vena cava superior. Sonda enteral con su extremo distal infradiafragmático.

Impresión diagnóstica:
Extenso enfisema pulmonar. Condensación y atelectasia de lóbulos inferiores y língula. Pequeño nódulo pulmonar derecho de naturaleza indeterminada. Ateromatosis aortocoronaria.